HALLAZGOS: Los nodulos pulmonares no han variado de tamaño. El nódulo de mayor tamaño se observa en el segmento ápico posterior del lóbulo superior izquierdo, mide 6,6 mm (media 7 mm). No han aparecido nuevos nódulos. Densidades perifericas de aspecto residual en el lóbulo superior derecho, sin cambios Broncocele calcificado en el lóbulo medio, sin cambios. Grandes vasos de configuración y calibre conservado. Placas ateromatosas calcificadas en las paredes aorticas No se observan linfonodos hiliares o mediastínicos aumentados de tamaño. Cambios post quirúrgicos en la región dorsal superior derecha, con escaso enfisema subcutáneo.
IMPRESIÓN: Pequeños nódulos pulmonares sin cambios al comparar con estudio anterior.